Informe de TC de tórax
Hallazgos: Examen limitado por artefactos de movimiento respiratorio. Árbol traqueo bronquial principal permeable. Pulmones parcialmente insuflados. Pequeños focos en vidrio esmerilado peribroncovasculares en el segmento anterior de lóbulo superior izquierdo. No se observa derrame pleural ni pericárdico. Corazón de tamaño normal. Calcificaciones en la válvula mitral. Arteria pulmonar de diámetro levemente aumentado, mide 30 mm. Aorta de calibre normal y con algunas calcificaciones parietales. Vasos supraaórticos de trayecto elongado. No se observan linfonodos mediastínicos aumentado de tamaño. No se observan lesiones óseas traumáticas ni destructivas. Espondilosis dorsal multisegmentaria. Pequeña hernia hiatal de 23 mm. Hallazgos: Focos de vidrio esmerilado del lóbulo superior izquierdo de aspecto inflamatorio - Infeccioso. Dilatación de la arteria pulmonar. Ateromatosis aórtica. Pequeña hernia hiatal.